Hallazgos: Árbol traqueo-bronquial principal permeable. Algunas dilataciones bronquiales cilíndricas bilaterales. Cambios postquirúrgicos de lobectomía inferior derecha. No se observa focos de condensación ni nódulos sospechosos. Derrame pleural derecho leve, de menor cuantía que en estudio previo, sin signos de complicación. Trazas de enfisema centrolobulillar. Corazón de tamaño normal. Calcificaciones coronarias. No se observa derrame pericárdico. Signos de trombosis crónica de vena innominada y porción proximal de vena cava superior. El resto de los grandes vasos mediastínicos se observan permeables. Placas ateromatosas en aorta y vasos supraaórticos, de superficie irregular en el origen de la arteria subclavia izquierda y aorta descendente. No se observan adenopatías mediastínicas. Reservorio de quimioterapia en área pectoral izquierda, con extremo distal insinuado en vena cava superior. Esqueleto torácico sin evidencias de lesiones traumáticas ni destructivas.
Impresión: Leve derrame pleural derecho, de menor cuantía que en estudio previo. Resto sin cambios.